INFORME DE TC DE TÓRAX

DESCRIPCIÓN DE HALLAZGOS:
Árbol traqueo-bronquial principal permeable. No se observan imágenes de condensación ni nódulos sospechosos. Nódulo sólido en el segmento anterior del lóbulo superior derecho, adosado a la cisura menor, con aspecto de linfonodo intrapulmonar (Imagen 131). Cicatriz retráctil en el segmento medial del lóbulo inferior derecho, asociada a dilatación bronquial y algunos broncolitos. Mínimo retículo subpleural posterior derecho, sin panal. Leve enfisema paraseptal y trazas de enfisema centrilobulillar. Leve dilatación de la aorta ascendente, mide 41 mm de diámetro. El resto de los grandes vasos mediastínicos presentan trayecto y calibre normal. Placas ateromatosas calcificadas aorto-coronarias. Corazón de tamaño normal. Cambios degenerativos de la columna dorsal. Pequeña hernia diafragmática derecha, de contenido graso, sin signos de complicación. Múltiples lesiones hepáticas de aspecto quístico.

IMPRESIÓN DIAGNÓSTICA:
Leve enfisema paraseptal y trazas de enfisema centrilobulillar. Escasos elementos de fibrosis cortical inespecifica en el LID. Ateromatosis aorto coronaria. Leve dilatación de la aorta ascendente.